DESCRIPCIÓN DE HALLAZGOS:
Examen limitado por artefacto de movimiento y adquisición en espiración. Tubo de traqueostomía con extremo distal a 45 mm de la carina. Árbol traqueo-bronquial principal permeable. Foco de condensación atelectásica en lóbulo inferior izquierdo. Atelectasia parcial del lóbulo inferior derecho. Superficies pleurales y pericardio sin alteraciones. Corazón de tamaño normal. Hipodensidad sospechosa de un trombo en tronco venoso braquiocefalico izquierdo adyacente al sitio de inserción del catéter venoso central. Resto de grandes vasos mediastínicos de trayecto y calibre normales. Linfonodo subcarinal de 10 mm. Esqueleto torácico sin lesiones traumáticas ni infiltrativas evidentes. Catéter subclavio izquierdo con extremo distal en vena cava superior.

IMPRESIÓN:
Foco de condensación basal izquierdo que impresiona de origen inflamatorio-infeccioso. Posible trombosis venosa braquiocefálica izquierda.